Tomografía computada de tórax

Hallazgos:
Artefacto de movimiento que disminuye calidad de la imagen. Árbol traque-bronquial permeable. Vidrio esmerilado en el segmento anterior del lóbulo superior derecho e izquierdo y segmento posterior lóbulo inferior derecho asociado a nódulos centrolobulillares, árbol en brote y engrosamiento bronquial. Atelectasia a parcial del segmento lingular inferior y leve en el segmento medial del lóbulo medio. Persiste un nódulo de bordes irregulares en el segmento posterior del lóbulo superior derecho que mide aproximadamente 11x11 mm asociado a vidrio esmerilado adyacente, pequeños nódulos satélites y tracción de la pleura visceral adyacente. No se observan imágenes de condensación. Enfisema pulmonar sin cambios. Superficie pleural y pericardio sin alteraciones. Corazón de tamaño normal. Grandes vasos mediastínicos de calibre y trayecto normal. Linfonodos mediastínicos e hiliares bilaterales levemente aumentados de tamaño, de hasta 12 mm. Engrosamiento pleural focal del hemitórax izquierdo. Esqueleto óseo sin lesiones traumáticas ni infiltrativas. Calcificación del ligamento longitudinal anterior dorsal baja.

Impresión diagnóstica:
Signos inflamatorios bronquiales y de la vía aérea distal. Nódulo persistente el lóbulo superior derecho con aspecto de una lesión neoplásica. Enfisema pulmonar.